TC de tórax

Hallazgos:
Tráquea y bronquios principales permeables. Tubo traqueal en posición baja a nivel de la carina. Ascenso del hemidiafragma izquierdo. Atelectasia parcial de los lóbulos inferiores, con bronquios permeables. Leve derrame pleural bilateral. Corazón de tamaño normal. Severo derrame pericárdico, con densidad algo mayor que el liquido (22 UH). Tronco de la arteria pulmonar mide 29 mm. Aorta de trayecto y calibre normal. Masa heterogénea en mediastino superior, mal definida de 74 x 35 mm, que se extiende anterior a la aorta ascendente distal, arco aórtico, en contacto con el tronco de la arteria pulmonar y los vasos supraaórticos. Falta de representación de tronco venoso braquiocefálico, parcialmente visible hacia distal. Vena yugulares, subclavias y vena cava superior observan permeables. Catéter venoso yugular derecho con extremo distal en vena cava superior. Algunas colaterales venosas en la pared torácica anterior a izquierda. Adenopatías mediastínicas paratraqueales bilaterales y subcarinales de hasta 12 mm. Linfonodos retropectorales bilaterales de hasta 10 mm. Adenopatías retrocrurales y retroperitoneales. Esqueleto torácico sin lesiones traumáticas ni destructivas. Alambres de esternotomía continuos. Sonda enteral avanzada en abdomen.

Impresión:
Masa en mediastino superior de aspecto neoplasico. Oclusión del tronco venoso braquiocefálico izquierdo. Adenopatías mediastínicas, retrocrurales y retroperitoneales. Leve derrame pleural izquierdo. Severo derrame pericardico. Tubo traqueal en posición baja.